Hallazgos: Árbol traqueo-bronquial principal permeable. Pulmones adecuadamente insuflados, sin imágenes de condensación ni nódulos de aspecto sospechoso. Superficies pleurales y pericardio sin alteraciones. Corazón de tamaño normal. Grandes vasos mediastínicos de trayecto y calibre normales. No se observan linfonodos mediastínicos aumentados de tamaño. Esqueleto torácico sin lesiones traumáticas ni destructivas evidentes. Nódulos tiroideos hipodensos (3) de hasta 7 mm.
Impresión diagnóstica: Estudio sin evidencia de diseminación de primario conocido en el tórax. Nódulos tiroideos hipodensos.